TC de tórax

Descripción de hallazgos:
Arbol tráqueo bronquial principal permeable. Ha aparecido un nódulo pulmonar de 5 mm en el segmento basal lateral del lóbulo inferior izquierdo (imagen 107). No se observan focos de condensación. Bandas atelectásicas en bases pulmonares, mayores a derecha. Se ha resuelto el leve derrame pleural bilateral visto en examen anterior. No se observan linfonodos mediastínicos aumentados de tamaño. Cámaras cardíacas de tamaño normal. No se observa derrame pericárdico. Grandes vasos mediastínicos de calibre normal. Esqueleto óseo sin alteraciones destructivas.

Impresión diagnóstica:
Pequeño nódulo pulmonar en el lóbulo inferior izquierdo de reciente aparición, de naturaleza indeterminada.